Tomografía computada de tórax
Descripción de hallazgos: Se obtiene adecuada opacificación de la arteria pulmonar y sus ramas principales, no identificando defectos de llene sugerentes de trombos. Dilatación del VI. Resto de las cámaras cardíacas de tamaño conservado. Pericardio fino, sin derrame. No se observa derrame pleural significativo ni neumotórax. Dilatación del tronco de la arteria pulmonar que alcanza 35 mm, mayor respecto al estudio previo. Árbol traqueo-bronquial principal permeable. Nódulo subpleural del segmento superior del LII sin cambios. No han aparecido nuevos nódulos. No se observan focos de condensación. Atelectasias en banda bilaterales. Aorta torácica de calibre conservado, con placas ateromatosas en el arco, en aorta descendente y en vasos supraaórticos. Origen desde la arteria subclavia izquierda del tronco de una arteria bronquial dilatada, tortuosa y con un aneurisma, sin cambios significativos. Dilatación de arterias bronquiales. No se observan lesiones óseas de aspecto agresivo. Reservorio de quimioterapia en región pectoral derecha, con extremo distal del catéter en vena cava superior. Pequeña hernia hiatal.
Impresión: Estudio sin evidencia de tromboembolismo pulmonar. Pequeño nódulo del LII, estable. Dilatación de la arteria pulmonar y del VD. Dilatación de arterias bronquiales, con aneurisma del tronco arterial bronquial sin cambios. Ateromatosis aórtica y de vasos supraaórticos.